Tomografía computada de tórax
Descripción de hallazgos: Las masas y nódulos pulmonares derechos permanecen sin cambios al comparar con estudio previo. Los nódulos ubicados en los siguientes segmentos del pulmón izquierdo han aumentado de tamaño: · Língula: 21 mm (media 10 mm). · Medial basal derecho: 14 mm (media 9 mm). · Medial basal izquierdo: 12 x 19 mm, (media 9 x 6 mm). · Basal posterior izquierdo: 11 mm (media 4 mm). Enfisema pulmonar bilateral. Tráquea y bronquios sin variaciones. Grandes vasos de configuración y calibre normal. Corazón de tamaño normal. Linfonodos mediastínicos sin variación.
Impresión: Control neoplasia pulmonar. Aumento de tamaño de nódulos pulmonares izquierdos.